Tomografía computada de tórax
Hallazgos: Árbol tráqueo-bronquial principal permeable. Grandes vasos mediastínicos de trayecto y calibre normal. Pequeñas placas ateromatosas calcificadas en el arco aortico. Pulmones bien insuflados, sin sombras de condensación . En el segmento superior del lobulo inferior izquierdo se observa dos nodulos de 2 mm de diámetro , uno de ellos calcificados. Linfonodo paratraqueal inferior derecho de 12 mm de diámetro. Corazón de tamaño normal. Calcificaciones en arterias coronarias.
Impresión: Ateromatosis calcica aortica y coronaria Adenopatía mediastínica paratraqueal inferior derecha. Nodulo calcificado de aspecto benigno en el lobulo inferior izquierdo. Nodulo de naturaleza indeterminada en el lobulo inferior izquierdo.